TC de tórax

Hallazgos:
Árbol traqueo-bronquial principal permeable. Pulmones hipo insuflados. En el segmento posterior del lóbulo superior derecho se observa un foco de condensación. No se identifican otras imágenes de condensación ni nódulos mayores a 3 mm. Moderado enfisema paraseptal y centrolobulillar, de predominio en los lóbulos superiores, algo confluente hacia el segmento posterior del LSD No se identifica derrame pleural ni neumotórax. Corazón de tamaño normal. Leve derrame pericárdico. Grandes vasos mediastínicos de trayecto y calibre normales. Placas de ateromatosis cálcica en arco aórtico Masa mediastínica anterior, compatible con conglomerado de adenopatías pretraqueales, paratraqueales, subcarinales, prevasculares, ventana aorto pulmonar e hiliares, las mayores en ventana aorto pulmonar de 23 mm y paratraqueal superior derecha de 26 mm. Además se identifican adenopatías cervicales bajas de hasta 16 mm Esqueleto torácico sin lesiones.

Impresión:
Masa mediastínica compatible con conglomerado de adenopatías. Considerar síndrome linfoproliferativo. Foco de condensación en el segmento posterior de LSD, compatible con neumonia. Moderado enfisema paraseptal y centrolobulillar.